Informe de TC de tórax

Hallazgos:
Árbol tráqueo-bronquial principal permeable. Grandes vasos mediastínicos de trayecto y calibre normal. Aorta con calcificaciones parietales. Pulmones bien insuflados, sin sombras de condensación. Nódulo de 3 mm de diámetro en el segmento anterior del lobulo superior izquierdo, sin cambios con respecto a tomografía previa. No se observa derrame pleural. No se observa linfonodos mediastínicos aumentados de tamaño. Corazón de tamaño normal. Calcificaciones en arterias coronarias.

Impresión diagnóstica:
Pequeño nódulo pulmonar de naturaleza indeterminada, sin cambios. Ateromatosis cálcica aórtica y coronaria.